Tomografía computada de tórax
Hallazgos: Árbol traqueo-bronquial principal permeable. No han aparecido focos de condensación ni nódulos pulmonares sospechosos. Tenues densidades centrolobulillares periféricas en los lóbulos superiores, sin cambios. Superficies pleurales y pericardio sin alteraciones. Corazón de tamaño normal. Grandes vasos mediastínicos de calibre conservado. Placas de ateroma parcialmente calcificadas en aorta descendente y arco aórtico, estas últimas de superficie irregular. No se observa adenopatías mediastínicas, hiliares ni axilares. Esqueleto torácico sin lesiones óseas de aspecto agresivo. Espondilosis dorsal. Irregularidad de la quinta costilla anterior derecha, que no ha variado. Pequeños nódulos tiroideos izquierdos.
Impresión: Examen sin evidencia de diseminación torácica. Ateromatosis aórtica. Nódulos tiroideos.